Informe de TC de tórax
Hallazgos: Vía aérea principal permeable. Grandes vasos mediastínicos de trayecto y calibre conservados. No se observa imágenes de condensación ni nódulos pulmonares sospechosos. Finas bandas atelectásicas en los lóbulos inferiores y lóbulo medio. No se observa derrame pleural. No se identifican adenopatías mediastínicas Corazón de tamaño normal. Pequeñas hernias diafragmáticas posteriores bilaterales, con contenido adiposo. Reservorio en pared torácica anterior derecha, con catéter con extremo en vena cava superior.
Impresión diagnóstica: Examen sin evidencias de diseminación intratoráxica de enfermedad de base.